Tomografía computada de tórax

Hallazgos:
Árbol traqueo-bronquial principal permeable. Pulmones adecuadamente insuflados, no se identifican focos de condensación ni nódulos sospechosos. Finas bandas atelectásicas en ambos lóbulos inferiores. No se identifica derrame pleural ni neumotórax. Corazón de tamaño normal, sin derrame pericárdico. Grandes vasos mediastínicos de calibre normal. Mínima ateromatosis cálcica en el arco aórtico. No se observan adenopatías mediastínicas. Esqueleto torácico sin lesiones de aspecto agresivo.

Impresión:
Examen sin evidencia de Neumonía COVID 19.